Tomografía computada de tórax

Hallazgos:
Árbol traqueo-bronquial principal permeable. Engrosamiento de las paredes bronquiales difuso. Parénquima pulmonar sin imágenes de condensación ni nódulos sospechosos. Leve enfisema pulmonar paraseptal. Atenuación en mosaico en los lóbulos inferiores, inespecífica. Pericardio sin alteraciones. Corazón de tamaño conservado. Calcificación de arterias coronarias. Grandes vasos mediastínicos de trayecto normal. Aumento de calibre de la arteria pulmonar, mide 32 mm. Calcificaciones parietales del arco aórtico y de la raíz aórtica leves. No se observa placas calcificadas en la aorta ascendente tubular. Linfonodos mediastínicos de tamaño normal. No se observa lesiones óseas traumáticas ni destructivas. Lesiones hepáticas hipodensas de aspecto quístico, la mayor en el segmento VI de 40 mm.

Impresión:
Dilatación del tronco de la arteria pulmonar. Ateromatosis aortocoronaria. Enfisema pulmonar.